TC DE TÓRAX
DESCRIPCIÓN DE HALLAZGOS: Vía aérea central permeable. Parénquima pulmonar de volumen normal, presentando alteración difusa de su arquitectura caracterizado por opacidad reticular fina intra lobulillar, bronquiectasias por tracción, sin panal, con distribución preferente basal y periférica. No observo foco de condensación. Corazón y vasos del mediastino de calibre y trayecto normal, no observo adenopatías mediastínicas. Ganglio calcificado en la región subcarinal e hilio pulmonar derecho, compatible con enfermedad granulomatosa antigua. No hay derrame pleural ni pericárdico.
IMPRESIÓN DIAGNÓSTICA: Enfermedad pulmonar difusa con elementos de fibrosis, patrón de posible UIP.